Hallazgos: Vía aérea principal permeable. Escaso retículo y densidades lineales subpleurales en el aspecto posterior de ambos lóbulos inferiores y en lóbulo superior derecho, con algunas imágenes quísticas subpleurales en base derecha, inespecíficas No se identifican focos de condensación. No se observan nódulos pulmonares mayores de 5 mm. Algunos pequeños nódulos de hasta 4 mm, a modo ejemplo en lóbulo medio (imágenes 112 y 138), en lóbulo inferior derecho (imagen 163) y en lóbulo superior izquierdo (imagen 61). No se identifica derrame pleural ni pericárdico. Grandes vasos mediastínicos de calibre conservado. Ateromatosis cálcica de la aorta y de vasos supraaórticos. Corazón de tamaño normal. Extensas calcificaciones en vasos coronarios. No se identifican linfonodos mediastínicos superiores mayores de 10 mm. Pequeña adenopatía prevascular de 7 mm, inespecífica. No se identifican lesiones óseas destructivas evidentes en el esqueleto torácico. Secuelas de fractura del quinto al noveno arcos costales izquierdos. Cambios degenerativos de la columna dorsal, con disminución de altura de cuerpos vertebrales. Aumento de la cifosis dorsal y del diámetro anteroposterior del la caja torácica. Aumento de tamaño del lóbulo tiroideo izquierdo, con un nódulo hipodenso de 25 mm. Calcificaciones en parénquima mamario de forma bilateral.
Impresión: Escaso retículo y quistes subpleurales, inespecíficos. Pequeños nódulos pulmonares inespecíficos. Ateromatosis cálcica de la aorta y de vasos supraaórticos. Ateromatosis de vasos coronarios. Bocio nodular, que puede ser mejor evaluado con ecografía.